Informe de TC de tórax

Antecedentes clínicos:
No disponibles en orden médica. Se compara con tomografías previas, última de marzo de 2017.

Hallazgos:
Vía aérea principal permeable. No se observa focos de condensación. Pequeños nódulos sólidos y en vidrio esmerilado los lóbulos superiores, sin cambios (imágenes 121, 80 y 128) y de 5 mm en el segmento basal lateral del lóbulo inferior derecho (224). No han aparecido otros nódulos. No se observa derrame pleural. Grandes vasos mediastínicos permeables y de calibre conservado. Corazón de tamaño normal, sin derrame pericárdico. No se observa adenopatías mediastínicas. Persisten muy tenues imágenes hipodensas en el esqueleto axial, sin variaciones. No se observa lesiones infiltrativas evidentes.

Impresión diagnóstica:
Pequeños nódulos pulmonares bilaterales, estables.